Tomografía computada de tórax
Descripción de hallazgos: Artefacto de movimiento que limita parcialmente el estudio. Árbol traqueo-bronquial principal permeable. Traqueocele posterolateral derecho de 3mm. Opacidades parcheadas en vidrio esmerilado de distribución predominantemente periférica, que compromete todos los lóbulos pulmonares, en mayor grado ambos lóbulos inferiores. Algunas de ellas se asocian a engrosamiento septal con aspecto de empedrado, y otros a pequeños focos de condensación. Nódulo sólidos subpleurales poligonales de hasta 5 mm (imágenes 151 y 182), con aspecto de linfonodos intrapulmonares. Superficies pleurales y pericardio sin alteraciones. Corazón de tamaño normal. Grandes vasos mediastinicos de trayecto y calibre normales. Tronco de la arteria pulmonar mide 24 mm. Adenopatía paratraqueal inferior derecha de 11mm. Pequeña hernia hiatal. No se observa lesiones óseas destructivas. Cambios degenerativos en columna cervical y dorsal media. Disminución de la densidad hepática en forma difusa.
Impresión: Hallazgos tomográficos altamente sugerentes de neumonía por COVID-19. Esteatosis hepática difusa. Peuqeña hernia hiatal.